Tomografía computada de tórax
ANTECEDENTES: Seminoma derecho. Vía aérea central permeable. Pulmones adecuadamente insuflados. En el lobulo inferior izquierdo, segmento basal posterior (imagen 123) se observa nódulo sólido de 5 mm de diámetro. En ambos lóbulos inferiores se observa además algunas opacidades centrolobulillares mal definidas, posiblemente residuos de los extensos focos de condensación visibles en tomografia computada previa. Superficies pleurales lisas, sin derrame. Vasos mediastínicos de trayecto y calibre conservado. El tronco de la arteria pulmonar mide 18 mm. No se observan linfonodos mediastínicos mayores a 10mm. Corazon de tamaño normal. Disminución del derrame pericárdico.
Impresión: Nódulo pulmonar solido de aparición reciente, sospechoso de metástasis.